TC de tórax
Hallazgos: En ambos pulmones se observan focos de condensación de distribución parcheada, periféricos, levemente más confluentes en los lóbulos inferiores, asociado a engrosamiento bronquial. Superficies pleurales normales. Grandes vasos de configuración normal. La aorta ascendente mide 32 mm. y la aorta descendente 26 mm. El tronco de la arteria pulmonar principal mide 19 mm. Corazón de tamaño normal. Placas de ateroma calcificadas en aorta y arterias coronarias. Linfonodos mediastínicos prominentes. Adenopatía mediastínica posterior de 18 mm. de diámetro.
Impresión: Focos de condensación pulmonar bilateral que pueden corresponder a neumonia. En el diagnóstico diferencial cabe mencionar una neumonia organizada. Adenopatía mediastínica posterior. Arterioesclerosis aórtica y de arterias coronarias.